Hallazgos:
Adecuado contraste de la arteria pulmonar y sus ramas principales. Defectos de llene en rama para el segmento basal medial del lóbulo inferior derecho y ramas subsegmentarias basales posterior, anteromedial y lateral del lóbulo inferior izquierdo compatibles con trombos. Tronco arterial pulmonar de calibre normal, mide 28 mm. Corazón aumentado de tamaño, a expensas de las aurículas. Relación VD / VI menor de 1. Calcificaciones del anillo mitral y plano valvular aórtico. Calcificaciones coronarias. Moderado derrame pericárdico. Aorta torácica de calibre normal, con placas de ateroma parcialmente calcificadas parietales. Linfonodos mediastínicos menores de 10 mm, algunos calcificados. Leve derrame pleural derecho, con pequeño componente intracisural. Vía aérea principal permeable. Extenso enfisema pulmonar, con bulas bilaterales. No se observa nódulos pulmonares sospechosos. Algunos nódulos pulmonares calcificados en el lóbulo superior derecho asociados a opacidades retractiles, descritas en examen previo. Bocio multinodular con extensión intratorácica, que determina disminución de calibre del lumen y desplazamiento de la tráquea hacia la derecha. Nódulo suprarrenal izquierdo sin variaciones.

Impresión:
Tromboembolismo pulmonar bilateral segmentario y subsegmentario sin signos de sobrecarga ventricular derecha. Moderado derrame pericárdico y leve derrame pleural derecho. Extenso enfisema pulmonar. Ateromatosis aortocoronaria. Bocio nodular endotorácico.